Informe de TC de tórax

Hallazgos:
Vía aérea principal permeable, con secreciones en la tráquea. Atelectasia parcial del lóbulo inferior izquierdo y bandas atelectásicas en la base derecha. Leve derrame pleural izquierdo y laminar derecho. Grandes vasos mediastínicos permeables y de calibre conservado. Cambios quirúrgicos de revascularización miocárdica, con puentes coronarios permeables. Corazón de tamaño normal, sin trombos intracavitarios. Fina imagen lineal subendocárdica hipodensa septoapical y lateral en el VI ¿isquémica?. Leve a moderado derrame pericárdico. No se observa colecciones líquidas delimitadas en el mediastino. Linfonodos mediastínicos menores de 10 mm. Esternotomía, bien alineada, sin diástasis ni imágenes de osteólisis. Aumento de volumen y densidad de las partes blandas pre y retroesternales a nivel del manubrio, con una colección líquida en el plano muscular, con pequeñas burbujas de gas, de aproximadamente 20 x 21 x 50 mm, presenta un fino trayecto hacia el plano cutáneo. Electrodos epicárdicos. No se observa lesiones óseas de carácter agresivo.

Impresión:
Cambios de aspecto inflamatorio de las partes blandas preesternales, con una pequeña colección líquida en el plano muscular, según lo descrito. Leve derrame pleural izquierdo y laminar derecho. Leve a moderado derrame pericárdico.